TC de tórax

Hallazgos:
Árbol traqueo-bronquial principal permeable. Opacidades centrolobulillares lineales y ramificadas de distribución bilateral y simétrica. Leve enfisema centrolobulillar. Alteraciones que no eran evidentes en tomografía previa. Superficies pleurales y pericardio sin alteraciones. Corazón de tamaño normal. Grandes vasos mediastínicos de trayecto y calibre normales. No se observan linfonodos mediastínicos aumentados de tamaño. Esqueleto torácico sin lesiones traumáticas ni infiltrativas evidentes.

Impresión diagnóstica:
Leve enfisema pulmonar y signos de bronquiolitis, los que no eran evidentes en tomografía previa.